Tomografía computada de tórax
Hallazgos: Árbol traqueo-bronquial principal permeable. Pulmones sin imágenes de condensación. Pequeño nódulo de 2 mm en segmento apical del lóbulo superior derecho (imagen 68). Pequeños nódulos parcialmente calcificados de hasta 3 mm en el segmento superior del LII (imagen 131) y otro de 2mm en el segmento basal posterior del lóbulo inferior derecho (imagen 200) posiblemente benignos. Superficies pleurales y pericardio sin alteraciones. Corazón de tamaño normal. Grandes vasos mediastínicos de trayecto y calibre normales. Placas ateromatosas hipodensas aórticas, con mínimas calcificaciones. Escasas calcificaciones en vasos supraaórticos. No se observan linfonodos mediastínicos aumentados de tamaño. Los cuerpos y elementos posteriores de las vértebras T8, T9 y T12 presentan marcado aumento difuso de su densidad, con irregularidad de la plataforma vertebral superior de T12. También se aprecia similar compromiso en los arcos costales izquierdos: en el aspecto lateral de la sexta costilla izquierda, posterior de la 9° costilla y posterior de la 10° costilla, esta última con expansión y reacción periostica. La glenoides y parte del cuerpo de la escápula izquierda también presenta compromiso difuso de la densidad ósea, de aspecto secundario. Nódulo tiroideo hipodenso en el lóbulo derecho de 11 mm y calcificación gruesa en el lóbulo tiroideo izquierdo, de 12 mm.
Impresión: Lesiones osteoblásticas en esqueleto torácico axial y periférico compatibles con lesiones secundarias de primario conocido. Pequeño nódulo pulmonar derecho, indeterminado. Nódulo tiroideo derecho.